TOMOGRAFÍA COMPUTADA DE TÓRAX

Antecedente: Neumonía. Obs TEP. Elevado. En el territorio vascular pulmonar no se observan defectos de llene que sugieran tromboembolismo. El tronco de la arteria pulmonar es de calibre normal, mide 29 mm. Corazón aumentado de tamaño. La relación VD / VI es menor de 1. Aterosclerosis aórtica, de troncos supraaórticos y de arterias coronarias. Dilatación de arterias bronquiales. Linfonodos mediastínicos levemente aumentados de tamaño. Esófago moderadamente distendida, con gas en su interior. Traquea y bronquios permeables. Pulmones hipoinsuflados. Focos de relleno alveolares y vidrio esmerilado en ambos lóbulos superiores, de distribución parcheada. Derrame pleural bilateral, mayor la derecha, sin evidencia de engrosamiento pleural. Atelectasia pasiva en lóbulos inferiores asociado al derrame. No se observan lesiones óseas destructivas.

IMPRESIÓN:
Examen sin hallazgos sugerentes tromboembolismo pulmonar o sobrecarga ventricular derecha. Cardiomegalia. Derrame pleural bilateral. Atelectasia de lóbulos inferiores asociado al derrame. Focos de el relleno alveolar en lóbulos superiores que pueden corresponder un compromiso infeccioso. Aterosclerosis aórtica y coronaria.